Informe de TC de tórax
Descripción de hallazgos: Vía aérea principal permeable. No se observan imágenes de condensación. Múltiples nódulos pulmonares sólidos bilaterales de distribución al azar, los mayores de hasta 7 mm en el segmento basal lateral del lóbulo inferior izquierdo. No se observa derrame pleural. Aorta torácica permeable y de calibre conservado. El tronco de la arteria pulmonar mide 30 mm. Corazón de tamaño normal. Linfonodos mediastínicos de tamaño normal.
Impresión: Nódulos pulmonares bilaterales, que sugieren, como primera posibilidad, implantes secundarios. Parece menos probable enfermedad granulomatosa.